TC de tórax

Hallazgos:
Adecuada opacificación de la arteria pulmonar y sus ramas, no identificando imágenes sugerentes de trombos. Tronco de la arteria pulmonar de 21 mm. Corazón de tamaño normal, con adecuada relación de las cámaras ventriculares. Pericardio fino, sin derrame. Aorta torácica de calibre normal, con placas ateromatosas en aorta y vasos supraaórticos. Superficies pleurales sin alteraciones. Linfonodos mediastínicos menores de 10 mm. Vía aérea principal permeable. Pulmones poco insuflados. Opacidades peribroncovasculares en vidrio esmerilado en el lóbulo inferior izquierdo, predominantemente en segmentos basales. Vía venosa epicutánea derecha con extremo distal en vena cava superior y sonda enteral avanzada al abdomen. Resto del estudio no muestra nuevos hallazgos.

Impresión:
Sin evidencia de tromboembolismo pulmonar. Opacidades en vidrio esmerilado en LII que pueden corresponder a un proceso inflamatorio-infeccioso en evolución.